HALLAZGOS:
Árbol tráqueo-bronquial principal permeable. Bronquio del segmento superior del lóbulo inferior izquierdo disminuido de calibre por compresión de la aorta descendente elongada. Dicho segmento presenta signos sugerente de atrapamiento aéreo. Pulmones bien insuflados, sin imágenes de condensación, ni atelectasias. No se observa derrame pleural. No se observa linfonodos mediastínicos aumentados de tamaño. Linfonodo subcarinal y algunos hiliares calcificados. Placas ateromatosas calcificadas de aorta y coronarias. Electrodos de marcapaso en aurícula derecha y ventrículo derecho. Hernia hiatal por deslizamiento. A nivel cervical derecho se observa una masa hipodensa, de 8 x 7,6 cm en sus ejes anteroposterior y transverso respectivamente, de pared fina y nodular. Desplaza, pero no invade vasos adyacentes y que por la localización puede depender de tiroides. Corazón aumentado de tamaño. Quistes renales derechos de hasta 7 cm.

IMPRESIÓN:
No hay evidencia de neumonia ni atelectasia. Masa tiroidea derecha.